Informe de TC de tórax

Hallazgos:
Examen técnicamente adecuado, con buena opacificación de la arteria pulmonar y sus ramas. Defecto de llene central asociado a dilatación de la rama segmentaria arterial para el segmento medial del lóbulo medio, sugerente de trombo agudo. No se identifica otros defectos de llene en el árbol arterial pulmonar que sugieran trombos. Tronco de la arteria pulmonar de 32 mm de diámetro. Cardiomegalia a expensas de las aurículas. La relación VD/VI < 1. Calcificaciones en el anillo valvular aórtico. Aorta de calibre normal, elongada. Ateromatosis aórtica, coronaria y de troncos supraaórticos. No se observa linfonodos mediastínicos aumentados de tamaño. Superficies pleurales y pericardio sin alteraciones. Árbol traqueo-bronquial principal permeable, con escasas secreciones bronquiales a izquierda y leve engrosamiento de las paredes bronquiales. Bronquiectasias lingulares contenido aéreo. Pulmones sin imágenes de condensación. Algunas imágenes nodulares mal definidas en el segmento posterior lóbulo superior derecho, asociado a tenues opacidades en vidrio esmerilado, también visibles en el lóbulo inferior derecho. Nódulo pulmonar poligonal adyacente a la cisura mayor derecha de 7 mm, posiblemente un linfonodo intrapulmonar (imagen 143). Ascenso del hemidiafragma izquierdo, con atelectasia parcial de segmentos basales ipsilaterales. Atelectasias subsegmentarias basales derechas. Mínimo enfisema centrolobulillar. Esqueleto torácico sin lesiones destructivas ni infiltrativas evidentes.

Impresión diagnóstica:
Tromboembolismo pulmonar segmentario para la rama arterial del segmento medial del lóbulo medio, de aspecto agudo y sin signos de sobrecarga ventricular. Aumento de calibre del tronco arteria pulmonar. Cardiomegalia. Calcificaciones en el anillo valvular aórtico. Ateromatosis aortocoronaria y de troncos supraaórticos. Opacidades nodulares y otras en vidrio esmerilado de predominio a derecha, que pueden tener un origen inflamatorio - infeccioso. Bronquiectasias lingulares con contenido aéreo. Mínimo enfisema pulmonar. Ascenso del hemidiafragma izquierdo, con atelectasia de segmentos basales izquierdos.